Informe de TC de tórax
Hallazgos: Artefacto de movimiento respiratorio y cardíaco. Adecuado contraste de arteria pulmonar y ramas centrales. Tenues imágenes lineales hipodensas centrales en las ramas segmentarias y subsegmentarias basales posterior y lateral del lóbulo inferior izquierdo, que pueden corresponder a trombos residuales o a artefacto por flujo. Tronco de la arteria pulmonar de calibre normal. Cámaras cardíacas de tamaño normal, con una relación VD / VI menor de 1. Aorta torácica de calibre normal. Como variante, la arteria vertebral izquierda se origina del arco aórtico. No se observan adenopatías mediastínicas ni hiliares. No se observa derrame pleural. Vía aérea principal permeable. Pequeño traqueocele posterolateral derecho. No se observa focos de condensación ni nódulos pulmonares sospechosos. Esqueleto torácico sin lesiones destructivas. Imagen hiperdensa puntiforme en el lóbulo tiroideo izquierdo.